Informe de TC de tórax
Hallazgos: Arbol tráqueo bronquial principal permeable. Atenuación pulmonar in-homogénea, lo que no ha variado con respecto a estudio previo. Persistiendo engrosamiento difuso de las paredes bronquiales. En el segmento apical del lóbulo superior derecho persiste un nódulo en vidrio esmerilado de 9 mm., sin variación. El límite entre segmento anterior y posterior de este mismo lóbulo persiste un nódulo de forma irregular, sólido, de 9 x 7 mm., que tras la administración de contraste presenta un realce mayor a 15 UH (pasa de 70 a 130 UH). Persistiendo engrosamiento liso de los septos interlobulillares sin variación. Aorta torácica de calibre normal sin alteración parietal. Arteria pulmonar aumentada de calibre a 31 mm. Corazón de tamaño normal, levemente desviado a la izquierda. No hay adenopatías mediastínicas hiliares ni supraclaviculares.
Impresión: Nódulo sólido del lóbulo superior derecho, de aspecto indeterminado, y con presencia de realce significativo tras la inyección de contraste, su tamaño no ha variado al comparar con estudio previo, se sugiere mantener en control. Nódulo en vidrio esmerilado, estable, del lóbulo superior derecho. Alteración difusa de la vía aérea con áreas de atrapamiento aéreo parchadas. Signos de hipertensión pulmonar.